TC de tórax

Hallazgos:
Árbol traqueo bronquial principal permeable. Pulmones sin focos de condensación. Bandas parenquimatosas cicatriciales y elementos de sutura pulmonar en lóbulo inferior derecho, como cambios post metastasectomía. Persisten dos pequeños nódulos sólidos de hasta 3 mm en el segmento basal lateral (imágenes 235 y 240). El resto de los nódulos pulmonares derechos no presentan cambios significativos de tamaño. El nódulo de mayor tamaño se ubica en el lóbulo medio y mide 8 mm (imagen 240). En pulmón izquierdo se observan múltiples nódulos sólidos, que no han variado significativamente su tamaño respecto al estudio previo. Los nódulo de mayor tamaño miden 6 y 8 mm y se localizan en el lóbulo inferior izquierdo (imágenes 226 y 239 respectivamente). No han aparecido nuevos nódulos pulmonares. Opacidades pleuroparenquimatosos biapicales residual, sin cambios. Leve enfisema centrolobulillar, sin cambios. Derrame pleural laminar derecho. No se observa derrame pleural izquierdo. Pericardio sin alteraciones. Corazón de tamaño normal. Grandes vasos mediastínico de trayecto y calibres normales. El tronco de la arteria pulmonar mide 26mm. No se observan linfonodos mediastínicos ni axilares aumentados de tamaño. Esqueleto torácico sin lesiones traumáticas ni infiltrativas evidentes.

Impresión:
Cambios postquirúrgicos de metastasectomía en lóbulo inferior derecho. Los restantes nódulos sólidos bilaterales, sin cambios de tamaño significativo respecto a estudio previo. Leve enfisema pulmonar.